TC de tórax

Descripción de hallazgos:
Tráquea y bronquios principales permeables. Pulmones poco insuflados, opacidad basal posterior bilateral, que se revierte por completo al adquirir en prono. Finas atelectasias subsegmentarias bibasales. Corazón de tamaño normal, estructuras vasculares del mediastino de calibre conservado no se demostró adenopatía en mediastino. No hay derrames pleurales ni pericárdico. En el esqueleto torácico no observo lesiones destructivas.

Impresión:
Estudio sin hallazgos de significado patológico específico.